Informe de TC de tórax

Descripción de hallazgos:
En el territorio vascular pulmonar no se observan defectos de llene que sugieran tromboembolismo. El tronco de la arteria pulmonar es de calibre normal. Corazón de tamaño normal. la relación ventrículo derecho- ventrículo izquierdo es menor de 1. Aorta torácica de calibre conservado. Traquea y bronquios permeables, de calibre normal. Parénquima pulmonar de estructura conservada, sin focos de condensación. No se observa derrame pleural.

Impresión:
Examen negativo para tromboembolismo pulmonar.